Descripción de hallazgos: Cánula de traqueostomía bien posicionada. Tráquea y bronquios principales permeables. Parénquima pulmonar marcadamente hipo insuflados, en éstas condiciones se identifica gruesas bandas de atelectasia que comprometen segmentos basales de ambos lóbulos inferiores, alteración de la arquitectura pulmonar caracterizada por retículo fino y bronquiectasias por tracción de predominio periférico, sin evidente panal. No se identifican foco de consolidación propiamente tal. Corazón, y vasos mediastínicos de calibre conservados, calcificación leve de la aorta torácica. No se demostró adenopatías mediastínicas. Sonda enteral por esófago torácico (2) con extremos dirigidos hacia el abdomen. No se demostró derrame pleural ni neumotórax. Pericardio fino y sin derrame.
Impresión diagnóstica: Enfermedad pulmonar difusa fibrosa. Atelectasias bi basales.